TC de tórax
Hallazgos: Arteria pulmonar permeable y de calibre conservado con adecuada permeabilidad de sus ramas principales y segmentarias. Corazón de tamaño normal. No hay adenopatias Bandas atelectasicas basales pulmonares bilaterales. No hay nodulos parenquimatosos ni derrame pleural.
Impresión: Examen negativo para TEP